INFORME DE TC DE TÓRAX

DESCRIPCIÓN DE HALLAZGOS:
Tráquea y bronquios: Mínimo engrosamiento bronquial. Parénquima: Sin focos de condensación o nódulos mayores de 5 mm. Pleural: Normal. Aorta torácica y arteria pulmonar de calibre conservado. Corazón: Normal. Linfonodos mediastínicos: Menores de 10 mm. Lipomatosis mediastínica. Esófago. Normal. Estructura ósea: Sin lesiones. Pared torácica: Sin hallazgos.

IMPRESIÓN DIAGNÓSTICA:
Examen sin hallazgos significativos.